Tomografía computada de tórax
Descripción de hallazgos: Tráquea y bronquios principales permeables. En el lóbulo superior izquierdo se observa un pequeño nódulo de 3 mm. No se observan focos de condensación ni signos de enfermedad intersticiales. Superficies pleurales normales. En el mediastino los grandes vasos presentan configuración y calibre conservado. Corazón de tamaño normal. No se observan linfonodos hiliares o mediastínicos aumentados de tamaño.
Impresión: Pequeño nódulo pulmonar izquierdo de aspecto tomográfico indeterminado. No se observan otros hallazgos.